TC de tórax

Hallazgos:
Árbol traqueobronquial principal permeable. No se observan imágenes de condensación. Nódulos sólidos de 4 mm en el segmento lateral del lóbulo medio (imagen 156) y de 3 mm apical derecho (65). No se observa nódulos de carácter sospechoso. Superficies pleurales sin alteraciones. No se observa derrame pleural. Corazón de tamaño normal. No se identifican derrame pericárdico. Calcificación de vasos coronarios. Grandes vasos mediastínicos de calibre trayecto normales. Leve ateromatosis aórtica. Como variante anatómica presenta un origen común de la las arterias innominada y carótida común izquierda. No se observa linfonodos mediastínicos ni hiliares aumentados de tamaño. Numerosas adenopatías axilares y supraclaviculares bilaterales de hasta 16 mm de eje menor. Adenopatía diafragmática anterior derecha de 8 mm. Esqueleto torácico sin lesiones de aspecto agresivo. Leve espondilosis dorsal y cambios degenerativos discales multisegmentarios.

Impresión:
Adenopatías axilares y supraclaviculares bilaterales y diafragmática anterior derecha. Ateromatosis cálcica aortocoronaria.